TOMOGRAFÍA COMPUTADA DE TÓRAX
HALLAZGOS: Árbol tráqueo-bronquial principal permeable. Grandes vasos mediastínicos de trayecto y calibre normal. Tronco de arteria pulmonar mide 18mm. Aorta ascendente mide 23 mm. Y su porcion descendente mide 20mm. Calcificaciones parietales aorticas. Pulmones bien insuflados, sin imágenes de condensación En el hilio izquierdo se observa un nódulo sólido de 15 mm que amputa el bronquio del segmento apico posterior y engloba el origen del bronquio segmentario anterior. Cercano a este, se observa un nódulo pulmonar sólido de bordes espiculados, de 13mm. en el segmento apicoposterior de lóbulo superior izquierdo.. Nódulo de 6 mm en segmento basal lateral izquierdo de contorno discretamente irregular. Opacidad focal en vidrio esmerilado, de contornos mal definidos en segmento apicoposterior del LSI. Quiste de 23 mm, de pared fina, en el limite entre el lóbulo medio y segmento superior del lóbulo inferior derecho,. No se observa derrame pleural. No se observa linfonodos mediastínicos aumentados de tamaño. Corazón de tamaño normal. Lesión focal esclerótica de bordes irregulares, de 13,7mm. en margen anterior de cuerpo vertebral T9, sin compromiso cortical, reacción periostal, si extensión a partes blandas adyacentes.
IMPRESIÓN DIAGNÓSTICA: Nódulo pulmonar e hiliar izquierdo, de aspecto neoplásico. Nodulo solido del lóbulo inferior izquierdo de naturaleza indeterminada. Lesión focal ósea, esclerótica, en cuerpo vertebral T9.